Tomografía computada de tórax
Hallazgos: Árbol traqueo-bronquial principal permeable. Leve engrosamiento bronquial difuso. Pulmones con opacidades parcheadas en vidrio esmerilado y condensaciones, bilaterales periférica y peribroncovasculares con leve predominio de los lóbulos inferiores. No se identifican nódulos pulmonares mayores de 5 mm de diámetro. No se identifica derrame pleural. Pericardio sin alteraciones. Corazón levemente aumentado tamaño. Grandes vasos mediastínicos de trayecto y calibre normales. Tronco arteria pulmonar de 26 mm de diámetro. Leve ateromatosis calcificada aórtica. Linfonodos aumentado de tamaño paratraqueal inferior derecho de 11 mm de diámetro, paratraqueal inferior izquierdo de 10 mm de diámetro y hiliar derecho. Glándulas tiroides aumentada tamaño con extensión hacia el tórax. Esqueleto torácico sin lesiones traumáticas ni destructivas evidentes.
Impresión: Neumonía multifocal, bilateral y difusa sugerentes de neumopatia por CoVID- 19. Leve ateromatosis calcificada aórtica. Adenopatías paratraqueal inferior derecha e izquierda y hiliar derecha. Leve cardiomegalia. Bocio tiroideo.